TC de tórax

Hallazgos:
Tráquea y grandes bronquios permeables. Alteración de la arquitectura pulmonar caracterizada por áreas de disminución de la atenuación y de la densidad vascular, que comprometen extensamente ambos campos con respeto relativo del lóbulo inferior izquierdo. Numerosas opacidades centrolobulillares ramificadas con patrón de árbol en brote. Foco de aumento de atenuación en vidrio esmerilado subsegmentarias en lóbulo inferior derecho. Cicatriz retráctil del vértice pulmonar izquierdo, pequeñas calcificaciones lineales en el lóbulo superior derecho. Corazón y vasos del mediastino de calibre y trayecto normal, leve derrame pericárdico. Moderada calcificación de la aorta y arterias coronarias. Ganglios parcialmente calcificados en la región subcarinal. Cambios de aspecto secuelar en el quinto arco costal derecho.

Impresión:
Extensa bronquiolitis obliterativa, asociada a pequeños focos de consolidación especialmente en lóbulo inferior derecho de aspecto inflamatorio - infeccioso. Ateromatosis aortocoronaria. Derrame pericárdico.